Descripción de hallazgos:
Árbol tráqueo-bronquial principal permeable. Pulmones bien insuflados, sin imágenes de condensación ni nódulos. Atelectasia subsegmentaria basal izquierda. Grandes vasos mediastínicos de trayecto y calibre normal. No se observan procesos expansivos o colecciones en el mediastino o regiones supraclaviculares. No se observa linfonodos mediastínicos aumentados de tamaño. Corazón de tamaño normal. No se observa derrame pleural. Hígado aumentado de tamaño, con prominencia del caudado y contorno irregular, levemente nodular. Quiste simple hepático de 10 mm. Cambios degenerativos en la columna dorsal. Hernias de Bochdalek con contenido adiposo.

Impresión diagnóstica:
Signos de daño hepático crónico